Hallazgos:
Árbol traqueo bronquial principal permeable. No se observan focos de condensación ni nódulos de aspecto sospechoso. Opacidades lineales en segmento anterior del lóbulo inferior derecho y segmento posterior del lóbulo inferior izquierdo, asociado a fenómenos de tracción del parénquima adyacente, con aspecto de cambios residuales. Opacidades centrolobulillares agrupadas en segmento superior del lóbulo inferior derecho, con aspecto de un foco de bronquiolitis. No se observa derrame pleural. Pericardio sin alteraciones. Corazón de tamaño normal. Ateromatosis coronaria. Grandes vasos mediastínicos de trayecto y calibre normales. Calcificación del ligamento arterioso. Timo de tamaño y densidad normales para la edad.. Linfonodos paracardiacos derechos, aumentados de tamaño, miden hasta 8 mm. Esófago intratorácico de trayecto habitual, sin colecciones adyacentes. Presenta leve dilatación, con contenido hidroaéreo, sin evidente engrosamiento parietal. Cambios postquirúrgicos a nivel del esófago cervical. No se identifican signos de neumotórax ni neumomediastino. Fractura antigua de séptimo arco costal posterior izquierdo. No se identifican otras lesiones óseas traumáticas ni destructivas.

Impresión diagnóstica:
Leve dilatación, con contenido hidroaéreo del esófago torácico. Cambios fibrocicatriciales bilaterales, pequeño foco de bronquiolitis en lóbulo inferior derecho.